Informe de TC de tórax
Hallazgos: Tráquea y bronquios principales permeables y de calibre normal. En el segmento antero-medial del lóbulo inferior izquierdo se observa un nódulo ovalado y de contornos bien definidos, que mide 1 cm. de diámetro y que presenta un volumen de 479 mm.3. En el segmento lingular inferior se observa otro nódulo de 5 mm. de diámetro mayor y que presenta un volumen de 48 mm.3. Luego de la inyección de contraste EV el nódulo de mayor tamaño presenta captación significativa. No se observan otros nódulos pulmonares, focos de condensación ni signos de enfermedad intersticial. En el mediastino los grandes vasos presentan configuración y calibre conservado. Corazón de tamaño normal. Linfonodos mediastínicos de estructura y tamaño conservado.
Impresión: Nódulos pulmonares izquierdos de aspecto tomográfico indeterminado. Se sugiere control en 3 meses con TAC sin uso de contraste EV